Descripción de hallazgos:
Árbol traqueo-bronquial principal permeable. Enfermedad pulmonar difusa caracterizada por densidades reticulares intralobulillares y vidrio esmerilado y elementos de fibrosis (bronquiolectasias por tracción). Su distribución en el plano axial es predominantemente periférica y leve predominio basal y posterior en el eje craneo caudal. No se observa panalización. Nódulo pulmonar de 5 mm en el segmento ápico-posterior del LSI, junto con otro nódulo de 2 mm en el mismo segmento. No se observa derrame pleural. Corazón de tamaño normal. Grandes vasos mediastínicos de trayecto y calibre normales. Ateromatosis cálcica aórtica y de arterias coronarias. Signos de cirugía de revascularización miocárdica. Linfonodos mediastínicos de hasta 10 mm, algunos con calcificaciones a nivel paratraqueal inferior derecho y subcarinal. Esqueleto torácico sin lesiones. Asas metálicas de estereotomía indemnes.

Impresión:
Enfermedad pulmonar difusa, con escasos elementos de fibrosis. Por la ausencia de panal, puede corresponder tanto a una neumonia intersticial usual (UIP) o neumonia intersticial no específica variedad fibrosa (NSIP), idiopática o secundaria (toxicidad a drogas entre otras causas). Pequeños nodulos pulmonares izquierdos de naturaleza indeterminada. Ateromatosis cálcica aórtica y de arterias coronarias.